Informe de TC de tórax

Hallazgos:
Árbol tráqueo bronquial principal permeable. Persisten imágenes de aspecto cicatricial calcificadas en lóbulo superior izquierdo, sin cambios. No se observa focos de condensación ni nódulos. No se observa linfonodos mediastínicos aumentados de tamaño. No se observa derrame pleural ni neumotórax. Grandes vasos mediastínicos permeables, de trayecto y calibre conservado. Aorta con calcificaciones parietales. Corazón de tamaño normal. Catéter de quimioterapia con extremo insinuado en aurícula derecha

Impresión:
Examen sin evidencias de diseminación de su enfermedad de base. Examen sin cambos con respecto a examen previo.